Hallazgos: Tráquea y bronquios principales permeables. Disminución global de volumen del pulmón izquierdo. Focos de condensación y engrosamiento bronquial en campo pulmonar izquierdo, de predominio periférico en língula y lóbulo inferior izquierdo con dilatación bronquial arrosariada. Pequeños nódulos centrolobulillares y engrosamiento bronquial con configuración de árbol en brote en el segmento posterior de lóbulo superior derecho. Opacidad de esmerilado en segmento anterior del lóbulo inferior derecho. Bandas atelectásicas subsegmentarias bilaterales. Corazón de tamaño normal. Pericardio sin alteraciones. Grandes vasos mediastínicos de calibre y trayecto conservado. Moderado derrame pleural izquierdo, con signos de loculación, asociado a engrosamiento pleural de aspecto liso y presencia de algunas burbujas de gas en su interior. Adenopatías epipericárdicas, prevasculares, paratraqueal izquierdo inferior, paraaórtica, subcarinales e hiliares izquierdas, está última de mayor tamaño de hasta 20 mm. También se observan algunos linfonodos axilares izquierdos y en la región retropectoral de morfología redondeada. Esqueleto torácico sin lesiones de aspecto destructivo ni infiltrativo.
Impresión: Empiema pleural izquierdo. Focos de condensación en campo pulmonar izquierdo y pequeños nódulos centrolobulillares en lóbulo superior derecho de origen infeccioso- Inflamatorio. Numerosas adenopatías mediastínicas e hiliares, de aspecto reactivo.